Hallazgos: Vía aérea principal permeable. Leve enfisema centroacinar en ambos pulmones. Nódulos pulmonares bilaterales, dentro de los cuales destaca un nódulo sólido de 5 mm (imagen 199) y una opacidad nodular subpleural de 11 mm en el segmento lateral del lóbulo medio (imagen 194); otros pequeños nódulos lingulares no mayores de 5 mm. Dos nódulos calcificados derechos, benignos. No se observa focos de condensación. Superficies pleurales y pericardio sin alteraciones. Corazón de tamaño normal. Tenues calcificaciones de la válvula aórtica. Grandes vasos mediastínicos de calibre y trayecto conservados. Ateromatosis calcificada aórtica. No se observa adenopatías mediastínicas ni hiliares. Linfonodos hiliares derechos parcialmente calcificados. Esqueleto torácico sin lesiones infiltrativas. Pequeño hemangioma del cuerpo vertebral de T7. Cambios degenerativos intervertebrales multisegmentarios dorsolumbares. Pequeñas hernias de Bochdalek bilaterales, con contenido adiposo. Pequeña hernia hiatal por deslizamiento.
Impresión: Nódulos pulmonares bilaterales de aspecto indeterminado. Leve enfisema centroacinar bilateral. Ateromatosis aórtica calcificada.